Descripción de hallazgos:
Vía aérea principal permeable. No se observan imágenes de condensación. Atelectásias subsegmentarias del lóbulo medio. Dos nódulos paracisurales a derecha de hasta 4 mm. Nódulos de hasta 3 mm en el lóbulo medio, algunos de ellos totalmente calcificados. No se observa derrame pleural ni neumotórax. Grandes vasos mediastínicos de trayecto y calibre normales, con algunas placas de ateroma parietales aórticas. Corazón aumentado de tamaño, destacando crecimiento de cavidades derechas. Calcificaciones en arterias coronarias. No se observan linfonodos mediastínicos mayores de 10 mm.

Impresión diagnóstica:
Nódulos pulmonares derechos de naturaleza indeterminada. Ateromatosis cálcica de aorta y de arterias coronarias. Cardiomegalia.